TC de tórax
Descripción de hallazgos: Vía aérea principal permeable. No se observa focos de condensación ni nódulos sospechosos. Superficies pleurales lisas. No hay derrame pleural. Leve engrosamiento septal periférico en lóbulo medio y lóbulo inferior derecho, inespecífico. Nódulo de 14 mm en el istmo tiroideo. Corazón de tamaño normal. Calcificaciones coronarias. Grandes vasos del mediastino de calibre normal, permeables. Ateromatosis cálcica aórtica y de troncos supraaórticos, con placa hipodensa ulcerada en el cayado aórtico, sin signos de disección. Linfonodos mediastínicos de tamaño normal. Esqueleto torácico sin lesión traumática ni destructiva.
Impresión: Ateromatosis cálcica aortocoronaria y de troncos supraaórticos, con placa ulcerada en el cayado aórtico. Nódulo del istmo tiroideo.